TOMOGRAFÍA COMPUTADA DE TÓRAX
HALLAZGOS: Árbol traqueo bronquial principal permeable. Pulmones adecuadamente insuflados, no se observa foco de condensación. No se observa nódulos pulmonares sospechosos. Superficies pleurales y pericárdica sin alteraciones. Corazón de tamaño normal. Grandes vasos mediastínicos de trayecto y calibre conservados. El tronco de la arteria pulmonar mide 28mm. No se observa linfonodos mediastínicos o hiliares aumentados de tamaño. Esófago de características normales. Esqueleto óseo torácico sin lesiones de aspecto traumático ni infiltrativo.
IMPRESIÓN: Examen sin hallazgos de significado patológico.